INFORME DE TC DE TÓRAX

HALLAZGOS:
Árbol tráqueo-bronquial principal permeable. Leve dilatación aneurismática de la aorta ascendente, de 40 mm. Resto de grandes vasos mediastínicos de calibre y trayecto normal. Opacidades centrilobulillares, en árbol en brote y tapones mucosos en bronquios subsegmentarios, bilaterales, sin cambios significativos. Escaso enfisema pulmonar centrilobullilar Bronquiectasias cilíndricas del lóbulo medio asociada a disminución de volumen. Nódulo en vidrio esmerilado de 8 mm en lóbulo superior izquierdo, adyacente a la cisura, sin cambios significativos (imagen 71). Corazón de tamaño normal. No se identifican adenopatías mediastínicas. No se observan lesiones óseas torácicas destructivas.

IMPRESIÓN:
Escaso enfisema pulmonar, signos de impactación mucosa en bronquios subsegmentarios. Bronquiectasias del LM. Nódulo en vidrio esmerilado en el lóbulo superior izquierdo, sin cambios. Dilatación aneurismática de la aorta torácica ascendente.